Tomografía computada de tórax
Hallazgos: Se obtiene contraste adecuado de la arteria pulmonar y sus ramas hasta nivel segmentario. No se observa defecto de llene sugerente de trombo. Tronco de la arteria pulmonar de calibre normal. Corazón de tamaño normal. Relación VD /VI menor a 1. No se observa foco de condensación. Banda atelectásica subsegmentaria en el lóbulo inferior izquierdo. No se observa derrame pleural. Tráquea y bronquios principales permeables. Aorta de trayecto y calibre normales. No se observa linfonodos mediastínicos aumentados de tamaño.
Impresión: Sin evidencia de tromboembolía pulmonar.